Tomografía computada de tórax

Descripción de hallazgos:
Árbol traqueo-bronquial principal permeable. Pulmones adecuadamente insuflados, sin imágenes de condensación ni nódulos. Superficies pleurales y pericardio sin alteraciones. Corazón de tamaño normal. Grandes vasos mediastínicos de trayecto y calibre normales. No se observan linfonodos mediastínicos aumentados de tamaño. El estudio con recontrucción ósea muestra rasgos de fracturas no desplazadas en las apófisis transversas izquierdas de L2 y L3.

Impresión:
Fracturas no desplazadas de las apófisis transversas izquierdas de L2 y L3.